Informe de TC de tórax

Hallazgos:
Árbol traqueo-bronquial principal permeable, con leve dilatación de la tráquea y los bronquios principales. Persisten los signos de enfermedad pulmonar difusa, caracterizados por extensas aéreas de panalización en los lóbulos inferiores, principalmente a derecha asociado a bronquiolectasias por tracción, sin variaciones significativas en su extensión. Persiste el área de condensación y vidrio esmerilado en el segmento superior del lóbulo inferior derecho y el foco de vidrio esmerilado del lóbulo medio, sin variación de tamaño. Enfisema paraseptal en los lóbulos superiores sin variaciones significativas. Derrame pleural laminar derecho. Adenopatía de 16 mm paratraqueal inferior derecha, subcarinales e hiliares derechas parcialmente calcificadas, sin variaciones significativas. Aumento de calibre de la arteria pulmonar y sus ramas principales. Leve ateromatosis aórtica. Dilatación de arterias bronquiales hasta 4 mm. Corazón aumentado de tamaño, con crecimiento de las cámaras derechas y de la aurícula izquierda. No se observa derrame pericárdico. Fracturas costales antiguas a derecha.

Impresión:
Enfermedad pulmonar difusa fibrosante, de patrón compatible con UIP, estable en relación a estudio previo. Persisten área de condensación y vidrio esmerilado en pulmón derecho, sin cambios. No es posible descartar origen neoplásico. Signos de hipertensión pulmonar. Enfisema pulmonar. Adenopatías mediastínicas. Ateromatosis aórtica.